Hallazgos:
Traquea y vía aérea central permeable, de calibre normal, no hay bronquiectasia. Pulmones de volumen normal, arquitectura conservada sin signos de enfermedad intersticial. Nódulo de 4 mm en el segmento lateral del lóbulo medio, de ubicación subpleural. No observo signos de enfermedad pulmonar intersticial. El corazón y los vasos del mediastino presentan calibre y trayecto normales, no se demostró adenopatías, algunas calcificaciones de la raíz aórtica y las arterias coronarias. No observo derrame pleural ni pericárdico.

Impresión:
Sin evidencia de enfermedad pulmonar difusa. Pequeño nódulo pulmonar de aspecto indeterminado, probablemente un linfonodo. Ateromatosis coronaria.